Descripción de hallazgos: Árbol traqueo-bronquial principal permeable. Tráqueocele derecho. Opacidades en vidrio esmerilado en el LSD que podrían corresponder a proceso inflamatorio-infeccioso. No se observa imágenes de condensación ni nódulos sospechosos. Superficies pleurales y pericardio sin alteraciones. Corazón de tamaño normal Grandes vasos mediastínicos de calibre y trayecto normal. Leve ateromatosis aórtica cálcica. Catéter de quimioterapia en pared torácica derecha con extremo distal en vena cava superior. No se observa linfonodos mediastínicos mayores de 10 mm. Espondilosis dorsal. Esqueleto torácico sin lesiones traumáticas ni destructivas. Cambios postquirúrgicos gastrectomía total.
Impresión diagnóstica: Examen sin hallazgos sugerentes diseminación en el tórax. Opacidades en vidrio esmerilado del LSD que podrían corresponder a un proceso inflamatorio-infeccioso. Leve ateromatosis de la aorta.